HALLAZGOS:
Árbol traqueo-bronquial principal permeable. No se observan imágenes de condensación. Opacidades nodulares bilaterales con atenuación en vidrio esmerilado, menores de 1 cm, de contornos parcialmente delimitados y en ambos pulmones, de similar densidad y diámetro que en estudios anteriores. No han aparecido otros nódulos. En el lóbulo inferior derecho se observa una opacidad focal de mayor tamaño y con una pequeña área de relleno alveolar periférica. Superficies pleurales y pericardio sin alteraciones. Corazón de tamaño normal. Pequeña calcificación en el tronco de la coronaria izquierda. Grandes vasos mediastínicos de trayecto y calibre conservado. El tronco de la arteria pulmonar mide 25 mm. Ateromatosis aórtica (Porción ascendente, arco y porción descendente). No se observan linfonodos mediastínicos aumentados de tamaño. Esqueleto torácico sin lesiones de aspecto agresivo. Pequeña hernia hiatal por deslizamiento.

IMPRESIÓN:
Nódulos pulmonares bilaterales con densidad en vidrio esmerilado, no específicos, sin variaciones. Pequeña opacidad focal en el lóbulo inferior derecho, posiblemente inflamatoria. Aterosclerosis aórtica y coronaria